TC DE TÓRAX
HALLAZGOS: Tráquea y bronquios permeables, de calibre normal. Banda parenquimatosa basal izquierda aspecto cicatricial. Pequeños nódulos pulmonares no mayores de 3 mm, uno en el lóbulo medio y tres en el lóbulo inferior izquierdo. No se observan focos de condensación. Superficies pleurales normales, sin derrame. Aorta torácica de trayecto y calibre conservado. Dilatación del VD y su tracto de salida. Disminución de calibre de las arterias pulmonares principales, particularmente la izquierda. No se observan linfonodos mediastínicos o hiliares aumentados de tamaño. No se observan adenopatías retrocrurales, subdiafragmáticas o de las cadenas mamarias. Adenopatía cervical inferior izquierdo de 1000 mm en el eje menor. No se observan adenopatías axilares. Suturas metálicas esternales.
IMPRESIÓN: Adenopatía cervical inferior izquierda. Pequeños nódulos pulmonares de naturaleza indeterminada. Banda cicatricial basal izquierda. Tetralogía de Fallot operada.